Tomografía computada de tórax

Hallazgos:
Árbol tráqueo-bronquial principal permeable. Grandes vasos mediastínicos de trayecto normal. El tronco de la arteria pulmonar mide 34 mm. Pulmones bien insuflados, sin imágenes de condensación ni nódulos. No se observa derrame pleural. Linfonodos mediastínicos, axilares, supraclaviculares, paracardiacos, retroperitoneales y cervicales laterales de hasta 14 mm. Corazón de tamaño normal. Derrame pericárdico laminar. No se visualiza el lóbulo tiroideo derecho.

Impresión:
Adenopatías axilares, supraclaviculares, paracardiacos, retroperitoneales y cervicales bilaterales. Aumento de calibre de la arteria pulmonar. Derrame pericárdico laminar.